TC de tórax
Descripción de hallazgos: Tráquea y bronquios principales permeables. Pulmones insuflados. Nódulo periférico subpleural espiculado de 7 mm en el segmento lateral del lóbulo medio, no evidentes en estudios previos. Nódulo de 4 mm basal posterior del lóbulo inferior derecho, que tampoco era evidente en los estudios previos. Dos pequeños nódulos de 3 - 4 mm en el segmento anterior del lóbulo superior izquierdo y segmento lateral del lobulo medio, permanecen estables. No observo adenopatias mediastínicas. Corazón y grandes vasos del mediastino de calibre y trayecto normales. Reservorio de quimioterapia pared torácica superior derecha con extremo distal en vena cava superior.
Impresión: Control de neoplasia en tratamiento, que muestra la aparición de dos nódulos pulmonares, especialmente aquel ubicado en el segmento lateral del lóbulo medio es sospechoso de implante, eventualmente controlar en 4 - 6 semanas para descartar una lesión inflamatoria. Resto de los pequeños nódulos pulmonares estables.